TC de tórax

Hallazgos:
Válvula aórtica tricúspide de velos finos no calcificados. Los diámetros (milímetro) de la raíz aórtica son: Anillo 20 Senos 39 Unión seno tubular 29. Aorta ascendente tubular 34. Arco aórtico de calibre normal, alcanzando 25 mm en el segmento transverso. Aorta descendente torácica a nivel de 24 mm proximal y 24 mm en el segmento distal. Moderada ateromatosis caracterizada por placas calcificadas en el arco y segmento descendente. Arteria pulmonar de calibre normal. Incidentalmente en el lóbulo inferior del pulmón izquierdo se observa un nódulo sólido de 6 mm, mal delimitado (imagen 140 ). Troncos supraaórticos con secuencia de origen convencional, presentando placas de ateroma no obstructivas. Ateromatosis coronaria, con placa de predominio calcificada.

Impresión:
Ateromatosis aortocoronaria. Nódulo pulmonar de naturaleza indeterminada, se sugiere controlar.